Descripción de hallazgos:
Árbol traqueo-bronquial principal permeable. Mínima dilatación bronquial cilíndrica bibasal. Tenues opacidades micronodulares en vidrio esmerilado centrolobulillares en los lóbulos superiores. Pulmones sin imágenes de condensación ni nódulos de morfología sospechosa. Pequeños nódulos calcificados bilaterales, benignos. Superficies pleurales y pericardio sin alteraciones. Corazón de tamaño normal. Calcificaciones coronarias. Grandes vasos mediastínicos de trayecto y calibre normales. Calcificaciones aórtica y de vasos supraaórticos. No se observa linfonodos mediastínicos aumentados de tamaño. Esqueleto torácico sin lesiones infiltrativas. Mínima retrolistesis de L1. Costilla cervical bilateral, como variante anatómica. Disminución difusa de la densidad hepática.

Impresión:
Opacidades nodulares en vidrio esmerilado centrolobulillares en lóbulos superiores, posiblemente bronquiolitis respiratoria en relación con hábito tabáquico. Ateromatosis coronaria, aórtica y de vasos supraaórticos. Esteatosis hepática difusa.